HALLAZGOS:
Se logra adecuado contraste a nivel de arteria pulmonar y ramas segmentarias. No se observan defectos de llene sugerentes de trombos. Arteria pulmonar a nivel de la bifurcación de calibre normal, mide 30 mm. Aorta ascendente mide 32 mm y aorta descendente 25 mm. Cámaras cardiacas de tamaño normal, sin desviación de septo y con relación VD/VI menor a 1. Árbol tráqueo-bronquial principal permeable. Grandes vasos mediastínicos de trayecto y calibre normal. A nivel de la língula persiste masa de bordes espiculados de aproximadamente 34 x 23 x en directa relación con este bronquio, sin cambios respecto a examen previo. Nódulo sólido de aproximadamente 11 mm en segmento basal posterior del lóbulo inferior izquierdo. La pleura adyacente a segmento ápico-posterior del lóbulo superior izquierdo se observa un área de engrosamiento de 7 x 1,5 cms. No se observa derrame pleural. Cirugía de revascularizacion miocardica. Pericardio sin alteraciones. Se observan adenopatía hilares izquierdas, paraaórtica y subcarinal, de hasta 13 mm. Lesiones líticas costales, en cuerpos vertebrales y escapular izquierda. Engrosamiento nodular de la glándula suprarrenal derecha.

IMPRESIÓN:
Examen negativo para tromboembolismo pulmonar. Masa pulmonar sugerente de neoplasia broncogénica, asociada a lesión pleural, adenopatías mediastínicas, hiliares y lesiones óseas líticas.